Descripción de hallazgos: Los pequeños nódulos pulmonares no presentan variaciones significativas. En particular el nódulo de 6 mm del segmento superior del lóbulo inferior derecho no ha crecido. El nódulo del segmento basal antero-medial del lóbulo inferior izquierdo ha desaparecido. En el parénquima vecino ha aparecido un pequeño foco de condensación lobulillar de aproximadamente 14 mm de diámetro. No se observa linfonodos mediastínicos aumentados de tamaño. Las estructuras vasculares mediastínicas no presentan alteraciones. No se observa derrame pleural. Cámaras cardíacas de tamaño normal.